Informe de TC de tórax

Descripción de hallazgos:
Vía aérea principal permeable. Focos de vidrio esmerilado y de relleno alveolar periféricos bilaterales que comprometen todos los lóbulos, con predominio en los lóbulos inferiores. No se observa derrame pleural ni neumotórax. Grandes vasos mediastínicos de calibre conservado. Corazón de tamaño normal. No se observa derrame pericárdico. Sin lesiones óseas de carácter agresivo.

Impresión:
Hallazgos tomográficos muy sugerentes de neumonía Covid 19.